Tomografía computada de tórax
Descripción de hallazgos: Vía aérea principal permeable. Los pulmones se observan bien insuflados, excepto por escasas opacidades atelectásicas basales bilaterales, de similar número. No se observan focos de condensación ni nódulos sospechosos. No se observa derrame pleural. Corazón de tamaño normal. Engrosamiento del pericardio de hasta 4 mm y mínima cantidad de líquido, menor que en estudio anterior. No observo hallazgos sugerentes de hipertensión venosa sistémica. Grandes vasos mediastínicos permeables, de calibre normal. El tronco de la arteria pulmonar mide 27 mm. La relación aorta/pulmonar es menor de 1. Leve aumento de tamaño de linfonodos mediastínicos, persisten menores a 10 mm. Linfonodos axilares derechos levemente aumentados de tamaño, menor que en estudios previos. No se identifican lesiones óseas de aspecto agresivo. Bocio nodular, sin cambios. Clips en el lecho vesicular.
Impresión: Engrosamiento del pericardio y mínima cantidad de líquido. Aumento relativo de calibre de la arteria pulmonar que sugiere algún grado de hipertensión vascular pulmonar. Leve aumento tamaño de linfonodos axilares derechos.